TC de tórax

Hallazgos:
Se obtuvo adecuada representación del territorio arterial pulmonar mediante la inyección de medio de contraste endovenoso. El tronco de la arteria pulmonar mide 2.9 cm. lo que se encuentra dentro de rangos normales, no se observa defectos de llene que sugieran la presencia de trombos, tampoco observo ramas estenóticas ni calcificaciones. Las arterias bronquiales impresionan de calibre normal. La aorta torácica de calibre normal. Se observa calcificaciones en el área de proyección de la arteria ascendente anterior. Corazón de tamaño levemente aumentado, destacando la presencia de reemplazo adiposo de la pared antero-septo apical sugerente de secuelas de infarto. No observo derrame pericárdico. Tráquea y bronquios principales permeables. Pulmones poco insuflados, no observando masas ni signos de compromiso pulmonar intersticial. No se demostró derrame pleural.

Impresión diagnóstica:
Sin evidencias de tromboembolismo pulmonar. En particular no observo signos de TEP crónico. Hallazgos compatibles con secuelas de infarto al miocardio antero apical asociado a cardiomegalia.